Tomografía computada de tórax

Hallazgos:
Tráquea y bronquios principales permeables. Compromiso pulmonar difuso caracterizado por opacidad reticular intralobulillar, bronquiolectasias por tracción y algunas opacidades en vidrio esmerilado, de distribución periférica y basal, sin panalización. Existen escasos lóbulos hiperlúcidos en al menos 2 lóbulos. Ganglios mediastínicos de tamaño en límite alto en ubicación paratraqueal inferior y subcarinal. La aorta torácica de calibre normal, presenta calcificación de la pared. El tronco de la arteria pulmonar mide 34 mm. Corazón de tamaño normal.

Impresión:
Enfermedad pulmonar difusa fibrosa de patrón de posible UIP. Ateromatosis aórtica.